INFORME DE TC DE TÓRAX
DESCRIPCIÓN DE HALLAZGOS: Árbol tráqueo bronquial principal permeable. Impactación mucosa periférica en el lóbulo medio. No se observa focos de condensación ni nódulos pulmonares sospechosos. Pequeño nódulo subsólido de 5 mm en el segmento apical del lóbulo superior derecho, sin cambios, inespecífico. Se han resuelto los signos de bronquiolitis descritos previamente. Leve enfisema paraseptal sin cambios. Grandes vasos mediastínicos de calibre y trayecto habituales. Pericardio sin alteraciones. Corazón de tamaño normal. Calcificaciones en arterias coronarias. Placas pleurales parcialmente calcificadas diafragmáticas bilaterales y en la región anterior del hemitórax izquierdo sin cambios. Las adenopatías descritas en el estudio previo han disminuido en número y tamaño, actualmente la de mayor tamaño hiliar derecha de 9 mm (previamente 14 mm). No se identifica la hiperplasia tímica descrita en estudio previo. Esqueleto torácico sin lesiones infiltrativas.
IMPRESIÓN DIAGNÓSTICA: Significativa disminución de tamaño y número de las adenopatías descritas en estudio previo. Resto del estudio sin cambios significativos.